TOMOGRAFÍA COMPUTADA DE TÓRAX
HALLAZGOS: Leve enfisema pulmonar. No se observan focos de condensación. No se observan nódulos pulmonares sospechosos. La imagen nodular visible en la radiografía corresponde a una fractura costal izquierda con signos reparativos. No se observa derrame pleural. Grandes vasos del mediastino de trayecto normal. La aorta ascendente mide 40 mm. y la descendente 30 mm. Arterio-esclerosis aórtica y de arterias coronarias. Corazón de tamaño normal. Pericardio sin alteraciones. Linfonodos hiliares y mediastínicos de tamaño normal.
IMPRESIÓN DIAGNÓSTICA: Fractura costal izquierda con signos reparativos que se corresponde con la imagen nodular visible en radiografía. Arterio-esclerosis aórtica y coronaria. Leve dilatación de aorta ascendente.